Informe de TC de tórax
Hallazgos: Leve dilatación de aorta ascendente con un diámetro máximo de 40 mm en la región tubular. Placas de ateroma en el cayado y aorta descendente. Válvula aórtica tricúspide con leve engrosamiento y una pequeña calcificación, sin limitación de su apertura. Arterias coronarias de calibres normales y permeables. Índice de calcio coronario = 0 Troncos supraaórticos permeables y de calibre conservado. La medidas de la aorta son las siguientes: Anillo valvular: 24 mm. Sinusal: 34 mm. Unión sinotubular: 30 mm. Ascendente: 40 mm. Cayado: 36 mm. Descendente: 26 mm. Arteria pulmonar de calibre conservado, mide 28 mm. Corazón de tamaño normal. Grosor ventricular izquierdo conservado. No se observan adenopatías mediastínicas o hiliares. Tráquea y bronquios permeables. No se observan focos de condensación o nódulos mayores de 3 mm. Superficies pleurales normales. Estructura ósea sin lesiones destructivas o infiltrativas.
Impresión: Leve dilatación de aorta ascendente.